Hallazgos: Árbol tráqueo-bronquial principal permeable. Amputación proximal del bronquio para el segmento superior del lóbulo inferior izquierdo, por un nódulo parenquimatoso que se evidenciaba en el examen previo, que ha aumentado de tamaño, extendiéndose hasta el hilio. Leve hidroneumotórax a derecha, con tubo de drenaje pleural avanzado a través de la fisura mayor con el extremo distal en el tercio medio posterior. Leve derrame pleural izquierdo. Engrosamiento pleural nodular derecho. Pulmones hipoinsuflados. Múltiples nódulos pulmonares bilaterales, que han aumentado de tamaño con respecto al estudio previo. Mayor engrosamiento septal en lóbulos inferiores y lingular. Adenopatía mediastínica e hiliares bilaterales, estas últimas de mayor tamaño que en examen previo, especialmente a izquierda, constituyendo un conglomerado. Múltiples lesiones heterogéneas en el parénquima hepático, la mayor ubicada en el segmento V - VI. Resto del estudio sin cambios.
Impresión: Leve hidroneumotórax derecho. Leve derrame pleural izquierdo. Engrosamiento pleural nodular derecho, compatible con implantes secundarios. Aumento de tamaño de los nódulos pulmonares bilaterales y mayor engrosamiento septal bibasal y lingular, lo que pueden corresponder linfangitis carcinomatosa. Resto del estudio sin cambios.